Informe de TC de tórax
Descripción de hallazgos: Vía aérea principal permeable. No se observa focos de condensación. Persiste nódulo sólido de 3 mm en el segmento apical del lóbulo superior derecho (imagen 69), sin cambios desde 2015. No se observa nódulos mayores de 4 mm. No se identifica derrame pleural. Corazón de tamaño normal. Pericardio sin alteraciones. Grandes vasos mediastínicos de trayecto normal. Tronco de la arteria pulmonar de calibre normal, mide 25 mm. Vena subclavia izquierda pequeña. No se observa adenopatías mediastínicas. Reservorio de quimioterapia en tejido celular subcutáneo de la región pectoral izquierda, con su extremo distal en la vena cava superior. Fracturas costales anteriores izquierdas, sin cambios. Atrofia de los músculos pectorales izquierdos.
Impresión: Pequeño nódulo del lóbulo superior derecho, sin cambios desde 2015. Resto sin hallazgos significativos.